Informe de TC de tórax
Hallazgos: Se obtiene contraste adecuado de la arteria pulmonar y sus ramas. El tronco de la arteria pulmonar se observa de calibre normal. Mide 2.9 cm de diámetro. No se observa defectos de llene sugerentes de trombo. En mediastino se obseva variante anatómica (vena cava izquierda persistente) que desemboca en el seno coronario. Cámaras cardíacas de tamaño normal. Relación ventrículo derecho-ventrículo izquierdo menor a 1. El árbol traqueo bronquial principal se observa permeable. No se observa focos de condensación. Imagen aislada de enfisema centrolobulillar. No se obseva derrame pleural.
Impresión diagnóstica: Examen negativo para tromboembolismo pulmonar.